Informe de TC de tórax
Descripción de hallazgos: Examen limitado en su interpretación debido a artefacto de movimiento. En estas condiciones no se observan evidentes defectos de llene en las arterias pulmonares que sugieran un tromboembolismo. El tronco de la arteria pulmonar es normal y no se visualizan signos de sobrecarga ventricular derecha. Traquea y bronquios principales permeables. Banda atelectásica basal derecha. No se observan focos de condensación ni nódulos pulmonares. Corazón de tamaño normal. Ateromatosis aórtica y de arterias coronarias. No se observan linfonodos mediastínicos o hiliares aumentados de tamaño. Adenopatía en relación a la cadena mamaria izquierda de 1,4 cm. y otra de 8 mm. a este mismo lado. Linfonodos paracardíacos levemente aumentados de tamaño. En la columna, pared costal, los omoplatos y en esternón se observan múltiples lesiones líticas con densidad de partes blandas asociado, destacando una de ellas de la 4° costilla izquierda de 2,3 cm. de diámetro.
Impresión: Examen negativo para tromboembolismo pulmonar. Ateromatosis aórtica y de arterias coronarias. Adenopatías en la cadena mamaria izquierda. Múltiples lesiones óseas líticas que pueden estar en el contexto de enfermedad metastásica o un mieloma.